TC de tórax

Descripción de hallazgos:
Cáncer de colon ascendente operado en 2015, dolor abdominal en estudio. Se compara con examen de 2017. Hallazgos. Vía aérea principal permeable. Bronquiectasias cilíndricas y varicosas bilaterales, mayores a derecha. Impactaciones mucosas de la vía aérea distal. No se observa focos de condensación. Nódulo pulmonar sólido de 8 mm de contorno bien definido ubicado en el segmento basal posterior del lóbulo inferior izquierdo (imagen 224, previo 6 mm), otro nódulo sólido de 5 mm en el segmento basal posterior del lóbulo inferior derecho, que no ha variado (210) y otro de 3 mm en el segmento basal posterior del lóbulo inferior izquierdo (216) que tampoco ha variado. Nódulos hipodensos tiroideos bilaterales pequeños. Grandes vasos mediastínicos permeables y de calibre conservado. Placas de ateroma predominantemente no calcificadas parietales aórticas y en troncos supraaórticos. Corazón de tamaño normal. No se observa derrame pericárdico. Calcificaciones en arterias coronarias. No se identificó derrame pleural ni adenopatías. Algunos linfonodos mediastínicos e hiliares derechos calcificados. Sin lesiones óseas de carácter agresivo.

Impresión:
Nódulos pulmonares bilaterales, uno del lóbulo inferior izquierdo de leve mayor tamaño que en examen previo. Bronquiectasias bilaterales. Ateromatosis aórtica. Nódulos tiroideos.